TOMOGRAFÍA COMPUTADA DE TÓRAX

HALLAZGOS:
Ha aumentado el derrame pericárdico encapsulado en el lado derecho. Se ha formado una colección líquida en la pared, en el punto de entrada de los cables de los electrodos epicárdicos, de aproximadamente 6 cm de diámetro en el eje cráneo caudal y 3.7 cm de diámetro transverso. Pudiera existir comunicación entre esta colección y el derrame pericardico Derrame pleural derecho de cuantía importante, sin cambios significativos. Derrame pleural izquierdo laminar, sin cambios significativos. Condensación global del lóbulo inferior derecho, sin variaciones. Drenaje pleural derecho sin cambios en su posición (con su extremo distal anterior y superior, sin relación con el derrame). Persiste un pequeño neumotórax laminar a derecha. Tubo endotraqueal cercano a la carina. Línea venosa en vena cava superior. Diástasis de la esternotomía. Fractura de la segunda asa de alambre. Dilatación del tronco de la arteria pulmonar. No se observa signos de edema pulmonar.